Informe de TC de tórax

Hallazgos:
Último examen para comparar de abril de 2019. Hallazgos. Vía aérea principal permeable. No se observa focos de condensación. Se ha resuelto el vidrio esmerilado del lóbulo superior izquierdo. Trazas de enfisema centroacinar. La condensación periférica del segmento basal lateral del lóbulo inferior derecho ha aumentado levemente de tamaño, mide 13 x 21 mm y medía 10 x 21 mm; también han aumentado de tamaño un nódulo subpleural del segmento basal lateral del mismo lóbulo (imagen 230), de 5 a 7 mm y otro en el mismo segmento, de similares características, de 5 a 9 mm (imagen 251). nódulo del segmento basal posterior del mismo lóbulo aumentado de 56 mm (234). Leve aumento de tamaño y densidad de un nódulo subpleural en segmento basal anteromedial del lóbulo inferior izquierdo, de 3 a 4 mm (201). Los restantes pequeños nódulos bilaterales periféricos, algunos excavado, no han variado significativamente. No ha aparecido derrame pleural. Corazón y vasos del mediastino sin cambios. Reservorio de quimioterapia derecho con extremo de catéter en vena cava superior. Sin lesiones óseas de carácter agresivo. Nódulo tiroideo derecho, también sin cambios. Esclerosis del cuerpo vertebral T4, sin variaciones. Pectus excavatum.

Impresión:
Aumento de tamaño de varios nódulos subpleurales de los lóbulos inferiores. Resolución del vidrio esmerilado del lóbulo superior izquierdo. Resto sin cambios significativos.